INFORME DE TC DE TÓRAX
HALLAZGOS: Aorta de trayecto tortuoso, con placas ateromatosas calciicadas en su trayecto y gran dilatación aneurismática de predominio a nivel torácico, con extensa endoprótesis aórtica que se extiende desde la aorta ascendente hasta la bifurcación de las iliacas. Se identifican areas de mayor densidad a nivel de la aorta torácica descendente, destacando en el tercio distal de ésta un área hiperdensa ,que podría corresponder a sangrado reciente, a este nivel la aorta torácica alcanza un diámetro mayor de hasta 8,8 cm. No se observan signos de hematoma retroperitoneal. A nivel intraabdominal se identifican cambios postquirúgicos, con clips quirúrgicos a nicel peripancreático y material protésico a nivel de la arteria renal izquierda, arteria mesentérica superior, y otro elemento protésico a nivel intercavoaórtico. Árbol traqueo-bronquial principal permeable. Pulmones regularmente insuflados, enfisema centro-acinar y paraseptal, de predominio en lóbulos superiores. Pequeñas opacidades en vidrio esmerilado en el lóbulo medio. Bandas atelectásicas bibasales. Derrame pleural bilateral, moderado a derecha y leve a izquierda. Aumento de tamaño de la imagen cardiaca. No se observan linfonodos mediastínicos aumentados de tamaño. Hígado de forma, tamaño y densidad normales, sin lesiones focales evidentes por este método sin contraste. Vía biliar intra y extrahepática de calibre normal. Vesícula biliar distendida, de pared fina, con calcificaciones a nivel del fondo y bacinete. Páncreas y bazo de forma y tamaño normales. Riñones normosituados, de forma conservada. Atrofia renal derecha. Se observan imágenes nodulares sugerentes de quistes bilaterales de hasta 2,1 cm. No se observa nefrolitiasis ni hidronefrosis. Vejiga poco distendida, sin cálculos. Próstata de tamaño aumentado, mide hasta 5,7 cm de diámetro transverso. Estómago poco distendido. Intestino delgado y colon de disposición y calibre normales. Múltiples divertículos a nivel de colon descendente y sigmoides, sin signos de complicación. No se observa líquido libre peritoneal ni linfonodos retroperitoneales mayores a 10 mm.
IMPRESIÓN DIAGNÓSTICA: Gran dilatación aneurismática de la aorta, con material de endoprótesis que presenta signos indirectos que sugieren sangrado reciente. No se observa signos de hematoma retroperitoneal. Ateromatosis aortoilíaca. Derrame pleural bilateral, moderado a derecha y leve a izquierda Enfisema pulmonar. Áreas focales en vidrio esmerilado a nivel del lóbulo medio, sugerentes de bronquiolitis. Bandas atelectásicas bibasales. Colelitiasis. Atrofia renal izquierda. Diverticulosis de colon, sin signos de complicación. Aumento del volumen prostático.